TC de tórax

Hallazgos:
Árbol traqueo-bronquial principal permeable. Pulmones adecuadamente insuflados, sin imágenes de condensación. Nódulos sólidos bilaterales, de distribución azarosa: de 9 y 10 mm en el segmento apical del LSD (Imágenes 41 y 48); de 7 mm en el segmento anterior del LSD (Imágenes 104), lateral del lóbulo medio (176), subpleural de 15 mm en el segmento superior del LID (Imagen 126),de 8 mm en el segmento anterior del LSI. Superficies pleurales y pericardio sin alteraciones. Corazón de tamaño normal. Grandes vasos mediastínicos de calibre conservado. Pequeñas adenopatías en cadenas mamarias internas de hasta 9 mm a izquierda y paracardíacas derechas de 5 mm. Esqueleto torácico sin evidencia de lesiones traumáticas ni destructivas

Impresión diagnóstica:
Nódulos pulmonares bilaterales de aspecto metastásico. Pequeñas adenopatías mamarias internas bilaterales y paracardíacas derechas.